TOMOGRAFÍA COMPUTADA DE TÓRAX
Antecedentes clínicos de obs neumonía en inmunocomprometido. Se dispone de tomografía computada previa del 25 de febrero del 2019 para comparar. Hallazgos. Hipoinsuflación pulmonar. Tráquea y bronquios permeables. Engrosamiento bronquial bilateral. Focos de rellene bronquiolar pulmonar bilateral, comprometiendo ambos lóbulos superiores, lóbulo medio y lóbulos inferiores. No se identifican áreas de condensación. No son visibles opacidades en vidrio esmerilado en la actualidad. Bandas atelectásicas subsegmentarias bibasales. No se observa derrame pleural. Corazón de tamaño normal. No se observa derrame pericárdico. Arteria pulmonar de 29 mm Aorta de calibre normal, con placas de ateroma calcificadas en el cayado. Leve ateromatosis en arteria subclavia izquierda. No se identifican adenopatías en mediastino. No se han agregado lesiones óseas destructivas. Se ha resuelto compromiso inflamatorio de pared anterior del tórax.
IMPRESIÓN: Engrosamiento bronquial y signos de bronquiolitis bilateral, que probablemente correspondan a fenómenos inflamatorios - Infecciosos en evolución. No son visibles cambios inflamatorios la pared anterosuperior del tórax en la actualidad. Resto sin cambios.